Hallazgos:
Examen técnicamente adecuado, con buena opacificación de la arteria pulmonar y sus ramas. No se observan defectos de llene en el árbol arterial pulmonar compatibles con trombos. Tronco de la arteria pulmonar de 25 mm de diámetro. Dilatación de vasos pulmonares parcialmente en ambos lóbulos inferiores tanto arteriales como venosos, la que presenta mayor diámetro que el bronquio acompañante hasta la periferia pulmonar. No se observan malformaciones arteriovenosas. Ateromatosis del arco aórtico, vasos supraaórticos y aorta descendente. Catéter venoso central derecho con extremo distal en vena cava superior, sin cambios. Corazón aumentado de tamaño a expensas de la aurícula izquierda. Calcificaciones en el del plano valvular aórtico y en las coronarias. No se identifica derrame pericárdico. No se observan linfonodos mediastínicos aumentados de tamaño. Leve derrame pleural bilateral, mayor a izquierda. No se observa neumotórax. Árbol traqueo-bronquial principal permeable. Han aumentado las opacidades en vidrio esmerilado, con mayor compromiso del lóbulo superior izquierdo y se ha extendido al lóbulo superior derecho y lóbulo medio. Su distribución es peribroncovascular y periférica. Leve reticulado subpleural bilateral inespecífico. Aumento del edema del tejido celular subcutáneo de la pared torácica. Resto del estudio sin variación significativa.

Impresión:
Dilatación vascular periférica en los lóbulos inferiores que podría estar en contexto de un síndrome hepatopulmonar. Aumento de la extensión de las opacidades en vidrio esmerilado bilaterales, que suponen una ocupación parcial del espacio aéreo, cuya etiología no podemos precisar. Leve derrame pleural bilateral Resto sin cambios.